TC DE TÓRAX
HALLAZGOS: Árbol traqueo-bronquial principal permeable. No se observa imágenes de condensación. Ha aparecido un nódulo subsólido mixto de 15 mm en el segmento anterior del lóbulo superior derecho, con componente sólido de 6 mm (imagen 177). Otros tenues focos de vidrio esmerilado peribroncovasculares en el mismo segmento pulmonar. Corazón de tamaño normal. Pericardio sin alteraciones. Líquido pleural laminar derecho residual. Grandes vasos mediastínicos de calibre y trayecto conservados. Cambios postquirúrgicos de resección de masa mediastínica. Adenopatía hiliar derecha de 13mm. Adenopatía cervical inferior derecha de 21 mm, sin cambios. Se han resuelto las adenopatías supraclaviculares izquierdas. Adenopatías retrocrurales derechas de hasta 17 mm, de baja densidad (de 15 mm en estudio previo). No se identifica lesiones óseas infiltrativas. Ya no se observa lesión ovalada en la pared torácica adyacente al decimo arco costal posterior derecho, donde se identifica cambios postquirurgicos con resección del 10º arco costal derecho; llama la atención aumento de volumen y densidad asimétrico de las partes blandas adyacentes a la cirugía, especialmente de la musculatura paravertebral ¿hematoma?. Suturas metálicas de esternotomía continuas.
IMPRESIÓN: Nódulo subsolido del lóbulo superior derecho de naturaleza indeterminada, que no se encontraba estudio previo. Se sugiere controlar en tres a seis meses. Adenopatías retrocrurales, supraclavicular e hiliar derechas, las retrocrurales de leve mayor tamaño. Cambios de aspecto postquirúrgico en pared torácica dorsal inferior derecha.